TC DE TÓRAX
HALLAZGOS: Examen técnicamente adecuado, con buena opacificación de la arteria pulmonar y sus ramas. No se observan defectos de llene en el árbol arterial pulmonar compatibles con trombos. Tronco de la arteria pulmonar de 19 mm de diámetro. Cámaras cardiacas de tamaño conservado, con relación VD/VI < 1. Grandes vasos mediastínicos de trayecto habitual. Ateromatosis cálcica de vasos supraaórticos, arco aórtico y aorta torácica descendente. No se observan linfonodos mediastínicos aumentados de tamaño. No se observa derrame pericárdico ni pleural. Árbol traqueo-bronquial principal permeable. Opacidades en vidrio esmerilado parcheadas bilaterales, asociadas a aplanamiento de la pared posterior traqueal, en contexto de hipoventilación. No se observan imágenes de condensación ni nódulos pulmonares mayores 5 mm. Quiste pulmonar de 11 mm en el segmento lateral del lóbulo medio, en situación paracisural. Esqueleto torácico sin lesiones traumáticas ni infiltrativas evidentes. Hígado de contornos nodulares, cisuras amplias y prominencia del lóbulo caudado.
IMPRESIÓN: Examen sin evidencias de tromboembolismo pulmonar. Quiste pulmonar de lóbulo medio. Ateromatosis cálcica de vasos supraaórticos y aorta. Signos de daño hepático crónico.